Informe de TC de tórax

Hallazgos:
Árbol tráqueo-bronquial principal permeable. Grandes vasos mediastínicos de trayecto y calibre normal. Aorta torácica presenta moderado ateroma con placas calcificadas en el arco y segmento descendente. Pulmones bien insuflados, sin imágenes de condensación ni nódulos. Escasas bullas subpleurales en lóbulos superiores. No se observa derrame pleural. No se observa linfonodos mediastínicos aumentados de tamaño. Corazón de tamaño normal. Cambios degenerativos en columna dorsal. Esqueleto torácico sin lesiones destructivas. Incidentalmente se observa un nódulo heterogéneo en el lóbulo derecho de glándula tiroides.

Impresión:
Nódulo tiroideo. Ateromatosis aórtica.